TC de tórax
Descripción de hallazgos: Escasos cambios postquirúrgicos en mediastino anterior. No se observa signos de recidiva local. El derrame y el engrosamiento del plano cisural a izquierda prácticamente han desaparecido. Ha aparecido derrame pleural laminar a derecha. Persisten los fenómenos congestivos en las bases pulmonares caracterizados por septos engrosados. Nódulos pulmonares calcificados sin variaciones. En el lóbulo superior derecho ha aparecido un pequeño nódulo de 4 mm. de diámetro con un halo en vidrio esmerilado. Linfonodos mediastínicos sin cambios de tamaño con respecto a TAC previo. Ateromatosis cálcica aórtica y coronaria. Silueta cardíaca aumentada de tamaño principalmente a expensas de aurícula derecha. No se observa derrame pericárdico.